Descripción de hallazgos:
Arteria pulmonar permeable y de calibre normal al igual que sus ramas principales y segmentarias sin evidencias de TEP Aorta permeable yd e calibre normal Corazon aumentado de tamaño sin derrame pericardico Linfonodos mediastínicos menores de 10 mm. Derrame pleural bilateral de moderada cuantia mayor a izquierda. Campos pulmonares moderadamente expandidos con multiples nodulos en ambos campos pulmonares compatibles con implantes secundarios